TC de tórax

Hallazgos:
Aorta torácica permeable y de calibre normal, sin imágenes parietales hiperdensas ni flap de disección. Origen de troncos supraaórticos permeables, normales. Tronco arteria pulmonar de calibre normal. No se observa defectos de llene sugerente de trombos en ramas pulmonares principales. Cámaras cardíacas de tamaño normal. No se observa derrame pericárdico. Linfonodos mediastínicos de tamaño normal. Presencia de tejido tímico en mediastino anterior, impresiona corresponder a hiperplasia. No se observa adenopatías axilares ni hiliares. No se observa derrame pleural. Vía aérea principal permeable. No se observa focos de condensación ni nódulos pulmonares sospechosos. Esqueleto torácico sin lesiones destructivas. Aumento de tamaño difuso de la glándula tiroides.

Impresión:
Bocio difuso.